Tomografía computada de tórax

Hallazgos:
Árbol traqueo-bronquial principal permeable. Pulmones adecuadamente insuflados, sin imágenes de condensación. Nódulos sólidos pulmonares bilaterales de 6 mm ubicados en region subpleural periférica del segmento anterior del lóbulo superior izquierdo (imagen 109) y segmento posterior del lóbulo superior derecho (imagen 150). Otros nódulos sólidos de 5 mm en la región central del segmento apical del lóbulo superior izquierdo (imagen 113), de 3 mm en el segmento anterior del LID (imagen 148) y segmento lateral del lóbulo medio (imagen 157 y 170). Superficies pleurales y pericardio sin alteraciones. Corazón de tamaño normal. Grandes vasos mediastínicos de trayecto y calibre normales. No se observan linfonodos mediastínicos aumentados de tamaño. Esqueleto torácico sin lesiones.

Impresión diagnóstica:
Nódulos pulmonares, en el contexto son sugerentes de implantes.